Tomografía computada de tórax
Hallazgos: Aumento de tamaño de las cámaras cardíacas. Calcificaciones de arterias coronarias. Dilatación de la aorta ascendente que alcanza 5.3 cm. de diámetro. Ateromatosis cálcica aórtica. Dilatación del tronco de la arteria pulmonar que alcanza 3.5 cm. de diámetro. Defectos de llene compatibles con trombos en ramas segmentarias basales del lóbulo inferior derecho. Bandas atelectásicas en el lóbulo medio y língula. No se observa foco de condensación. No se observa derrame pleural. Aorta descendente elongada.
Impresión diagnóstica: Tromboembolismo pulmonar. Signos sugerentes de hipertensión pulmonar. Aneurisma de la aorta ascendente. Ateromatosis cálcica aórtica y coronaria.